Informe de TC de tórax

Hallazgos:
Vía aérea principal permeable. Engrosamiento de las paredes bronquiales bilateral. No se observan imágenes de condensación. Enfisema paraseptal y centrolobulillar bilateral, mayor en los lóbulos superiores. El nódulo de contorno espiculado del segmento posterior del lóbulo superior derecho (imagen 103), ha disminuido su densidad en forma significativa. Persisten algunos nódulos pulmonares bilaterales, el mayor de 6 mm en el segmento basal lateral del lóbulo inferior derecho, sin cambios. Han aparecido algunas opacidades centrolobulillares en los lóbulos inferiores, posiblemente inflamatorias. Atelectasias subsegmentarias en lóbulo medio, língula y lóbulos inferiores. No se observa derrame pleural ni neumotórax. Engrosamiento pleural nodular aislado en el segmento superior del lóbulo inferior izquierdo, inespecífico. Grandes vasos mediastínicos de calibre conservado, con placas de ateroma parietales aórticas, algunas de superficie irregular. Corazón de tamaño normal. Calcificaciones en arterias coronarias. No se observan linfonodos mediastínicos aumentados de tamaño. Persisten linfonodos hiliares bilaterales de similar tamaño que en examen previo. Hernias diafragmáticas posteriores bilaterales con contenido adiposo. Fracturas costales bilaterales de aspecto antiguo, de segundo al octavo arcos costales anteriores.

Impresión:
Adenopatías hiliares bilaterales, estables en tamaño. Nódulos pulmonares bilaterales de naturaleza indeterminada. Disminución de la densidad del nódulo del lóbulo superior derecho. Enfisema pulmonar. Ateromatosis cálcica aórtica y de arterias coronarias.